TC de tórax

Descripción de hallazgos:
Árbol traqueo-bronquial principal permeable. Engrosamiento parietal bronquial difuso. No se observa focos de condensación ni nódulos mayores de 4 mm. Opacidades en vidrio esmerilado multifocales bilaterales. Atelectasias bibasales. Superficies pleurales y pericardio sin alteraciones. Corazón de tamaño normal. Grandes vasos mediastínicos de calibre normal. Ateromatosis aorto coronaria. No se observan linfonodos mediastínicos aumentados de tamaño. Esqueleto torácico sin lesiones.

Impresión:
Engrosamiento parietal bronquial difuso y opacidades en vidrio esmerilado multifocales bilaterales, pueden tener origen inflamatorio - infeccioso. Ateromatosis aorto coronaria.